Tomografía computada de tórax

Hallazgos:
Árbol traqueo-bronquial principal permeable. Han aparecido tres opacidades nodulares focales peribroncovasculares en el segmento anterior del LSD adyacentes a la cisura menor. Estabilidad de los dos pequeños nódulos del segmento anterior del LSI y del nódulo subpleural del segmento superior del LID, descritos en el examen previo. Superficies pleurales y pericardio sin alteraciones. Corazón de tamaño normal. Grandes vasos mediastínicos de trayecto y calibre normales. Algunas placas de ateroma parcialmente calcificadas en la aorta descendente y origen de troncos supraaórticos. No se observa linfonodos mediastínicos aumentados de tamaño. Esqueleto torácico sin lesiones traumáticas ni infiltrativas evidentes. Cambios postquirúrgicos en relación a esófago-entero anastomosis, sin lesiones adyacentes. Marcapasos sobre el músculo pectoral izquierdo, con cable continuo y con su extremo distal situado en VD.

Impresión diagnóstica:
Opacidades nodulares focales en el lóbulo superior derecho, que pueden ser de origen inflamatorio. Pequeños nódulos pulmonares bilaterales, estables. Ateromatosis aórtica.